TC de tórax

Descripción de hallazgos:
Arbol traqueo-bronquial permeable. Grandes vasos mediastínicos de trayecto y calibre normal. No se aprecian nódulos pulmonares sospechosos. No se observan condensaciones ni derrame pleural. No se visualiza neumotórax. No se observan adenopatías mediastínicas. Corazón de tamaño normal. No se visualizan lesiones óseas torácicas destructivas.

Impresión:
No se observan signos de diseminación torácica de patología de base, en este estudio.